INFORME DE TC DE TÓRAX
HALLAZGOS: El nacimiento de las arterias coronarias es normal. La medición del calcio coronario es de 1007.2 UA, por lo que no realiza la fase angiográfica. Extensas placas de ateroma calcificadas en todas las arterias coronarias. La aorta ascendente mide 40 mm. Placas de ateroma calcificadas en la porción visible de la aorta. El tronco de la arteria pulmonar mide 27 mm. Parénquima pulmonar visible sin alteraciones.
IMPRESIÓN: Extensa enfermedad ateromatosa coronaria, con índice de Agatson de 1007.2 UA (muy alto riesgo). Leve dilatación de aorta ascendente. Ateromatosis aórtica.